HALLAZGOS:
Opacificación adecuada de la arteria pulmonar y sus ramas con la inyección de contraste endovenoso. El tronco de la arteria pulmonar mide 2.7 cm y es permeable al igual que las ramas intrapulmonares. Corazón se ve aumentado de tamaño y el ventrículo derecho se ve dilatado de modo que la relación de diámetro entre el ventrículo derecho y el ventrículo izquierdo es mayor a 1. Aorta torácica de calibre normal, sin alteraciones parietales. Abundantes linfonodos prevasculares, paratraqueales superiores y aorto pulmonares, asociados a aumento de la densidad del tejido adiposo subcutáneo y mediastínico. Derrame pleural bilateral de moderada cuantía. Significativa elevación de ambos hemidiafragmas, mayor a derecha, producto de ascitis abdominal. Tráquea y bronquios principales permeables. Tubo traqueal bien posicionado. No hay opacidad pulmonar sugerente de infartos. Atelectasia de ambos lóbulos inferiores masiva. Nódulo subsólido de 1 cm en el segmento anterior del lóbulo superior derecho.

IMPRESIÓN:
Sin evidencias de tromboembolismo. Signos de edema generalizado, derrame pleural bilateral. Atelectasia de lóbulos inferiores en este contexto. Adenopatias mediastínicas. Nodulo pulmonar.